Descripción de hallazgos: Tráquea y bronquios principales permeables. Leve engrosamiento bronquial difuso. Pequeños nódulos centrolobulillares de predominio en lóbulos superiores. No se observan nódulos pulmonares sospechosos. Tampoco condensaciones. Trazas de enfisema centrolobulillar y leve enfisema paraseptal. Superficies pleurales sin alteraciones. Corazón de tamaño normal. Pericardio fino. Grandes vasos mediastínicos de trayecto y calibre normal. No se observan adenopatías mediastínicas. Linfonodos axilares izquierdos parcialmente calcificados de aspecto residual. Discreta ginecomastia nodular bilateral. Esqueleto torácico sin lesiones de aspecto agresivo.
Impresión diagnóstica: Sin evidencia de diseminación torácica. Signos de bronquiolitis respiratoria asociada al hábito tabáquico. Leve enfisema pulmonar.